Tomografía computada de tórax
Hallazgos: Árbol traqueobronquial principal permeable. Parénquima pulmonar sin imágenes de condensación ni nódulos sospechosos. Superficies pleurales y pericardio sin alteraciones. Corazón de tamaño normal. Grandes vasos mediastínicos de trayecto y calibre normales. No se observa linfonodos mediastínicos aumentados de tamaño. Linfonodos paracardiacos aumentados de tamaño, el mayor caudal a derecha, mide 10 mm. Adenopatías cervicales bajas izquierdas. Linfonodos axilares aumentado de tamaño, de hasta 10 mm, más evidentes en el lado derecho. No se aprecia lesiones óseas traumáticas ni destructivas.
Impresión diagnóstica: Adenopatías axilares, paracardiacas y cervicales inferiores izquierdas.